Informe de TC de tórax
Hallazgos: Árbol traqueo-bronquial principal permeable. Disminución de volumen del lóbulo medio de aspecto cicatricial. Pequeños nódulos calcificados de 4 y 2 mm. en segmentos basal lateral y basal posterior derechos. Pequeño nódulo de 2 mm en segmento lateral del lóbulo medio derecho de aspecto benigno. Nódulo paracisural izquierdo en la región superior de 3 mm. Bandas atelectásicas bi basales. Corazón de tamaño normal. Grandes vasos mediastínicos de trayecto y calibre normales, con algunas placas calcicas parietales en vasos supra aorticos. No se observan linfonodos mediastínicos aumentados de tamaño. Esqueleto torácico sin lesiones.
Impresión: Nódulo pulmonar izquierdo de naturaleza indeterminada. Atelectasia parcial del lóbulo medio. Bandas atelectásicas bi basales.